TC de tórax

Hallazgos:
Calcificación severa de la válvula aórtica. Los diámetros aproximados de la raíz aórtica, en esta adquisición sin contraste endovenoso, corresponden a: Anillo 24 mm. Senos 40 mm. Unión seno tubular: 34 mm. Dilatación aneurismática de la aorta ascendente tubular que a nivel de arteria pulmonar alcanza 52,5 mm. Arco aórtico de calibre normal con origen convencional de los troncos supraaórticos. Aorta descendente de calibre normal. No hay calcificación significativa de la aorta ascendente, hay calcificación leve del arco. Pericardio fino y sin derrame. No hay contacto directo de estructuras cardíacas o vasculares mediastínicas con la cara posterior del esternón existiendo un plano de clivaje adiposo a este nivel. Tráquea y bronquios principales permeables, no se demostró un foco de consolidación pulmonar parenquimatosa.

Impresión:
Esclerosis calcificada severa de la válvula aórtica. Aneurisma de la aorta ascendente con diámetro máximo del segmento tubular 52,5 mm.